INFORME DE TC DE TÓRAX
HALLAZGOS: Reservorio de quimioterapia infraclavicular derecho, con extremo distal en vena cava superior. Tubo de drenaje ingresando por región axilar derecha baja con extremo distal en colección heterogénea, predominantemente sólida, ubicada en el hueco axilar, por debajo del músculo pectoral mayor, que mide 55 x 82 x 116 mm. en sus ejes transverso, anteroposterior y cefalocaudal respectivamente. Otra masa en el espesor del tejido celular subcutáneo, similar densidad se observa lateral a la escápula y mide 31 x 47 x 46 mm en los mismos ejes. No se encuentran asociadas a aumento de atenuación del tejido celular subcutáneo vecino. Actualmente la masa dorsal lateral derecha no se identifica. Adenopatías axilares ipsilaterales de hasta 16 mm de eje corto. Vena subclavia derecha impresiona aumentada de diámetro con algunos cambios inflamatorios tejido adiposo adyacente. No se observan defectos de llene en el árbol arterial pulmonar compatibles con trombos. Tronco de la arteria pulmonar de 26 mm de diámetro. Cámaras cardiacas de tamaño conservado, con relación VD/VI < 1. Grandes vasos mediastínicos sin alteraciones. No se observan linfonodos mediastínicos aumentados de tamaño. Superficies pleurales y pericardio sin alteraciones. Árbol traqueo-bronquial principal permeable. Pulmones adecuadamente insuflados, sin imágenes de condensación ni nódulos. Esqueleto torácico sin lesiones.
IMPRESIÓN: Hallazgos sugerentes de trombosis de vena subclavia derecha. Masas sólidas, axilares con cambios inflamatorios adyacentes. Adenopatías axilares.